Informe de TC de tórax
Hallazgos: Estudio limitado por artefacto de movimiento. Tubo de endotraqueal a 22 mm de la carina. Tráquea y bronquios principales permeables. Grandes vasos mediastínicos de trayecto y calibre normal. Placas de ateroma cálcico en cayado aórtico y arteria subclavia derecha. Derrame pleural bilateral moderado asociado a atelectasias segmentarias en lóbulos inferiores y medio, sin cambios significativos al comparar con estudio anterior. Sin otras imágenes de condensación ni nódulos. No se observa adenopatías mediastínicas. Corazón de tamaño normal. Catéteres venosos yugular y de inserción periférica derechos con extremos distales en vena cava superior. Se ha resuelto el enfisema de las partes blandas de la pared torácica.
Impresión diagnóstica: Derrame pleural bilateral moderado y atelectasias segmentarias en lóbulos inferiores y medio, sin cambios significativos.